Hallazgos: Árbol tráqueo bronquial principal permeable. Ascenso del hemidiafragma derecho. Persiste alteración de la arquitectura pulmonar, caracterizada por opacidades de retículo intralobulillar subpleural de predominio en los lóbulos inferiores y lóbulo medio, asociado a bronquiolectasias y bronquiectasias por tracción, sin imágenes de panalización, con signos de disminución de volumen de los segmentos comprometidos, que no ha variado en extensión. Nódulos pulmonares menores a 4 mm, sin cambios respecto a examen previo. No se observa nódulos sospechosos. No se identifica derrame pleural. Corazón de tamaño normal. Pericardio sin alteraciones. Grandes vasos del mediastino de trayecto y calibre conservado. Calcificaciones parietales aorticas, de arterias coronarias y troncos supraaórticos. Linfonodos mediastínicos aumentados de tamaño, sin cambios respecto a examen previo. Pequeño nódulo hipodenso tiroideo derecho. Hemangioma en el cuerpo vertebral de T5. Espondilosis dorsal e incurvación escoliótica de columna dorsal media de convexidad derecha.
Impresión: Enfermedad pulmonar difusa con fibrosis, sin cambios significativos respecto a estudio previo. Pequeños nódulos pulmonares, sin cambios. Ateromatosis aorto-coronaria y de vasos supraaórticos.